Informe de TC de tórax

Hallazgos:
Arbol traqueal principal permeable. Pulmones bien insuflados. En el segmento posterior del lóbulo superior derecho se observa imagen de condensación con broncograma aéreo y una pequeña imagen de excavación central. En el parénquima adyacente se observa algunas imágenes en árbol en brote. Resto del parénquima pulmonar sin alteraciones. También se observa un derrame pleural de leve cuantía que impresiona estar loculado en el aspecto posterior del lóbulo inferior derecho. Se observa una fina banda atelectásica basal izquierda y a derecha. Grandes vasos mediastínicos sin alteraciones. La arteria pulmonar en su tronco es de calibre normal (2,4 cm). Corazón de tamaño normal. No se observa linfonodos mediastínicos mayores a 10 mm.

Impresión diagnóstica:
Neumonia de segmento posterior del lóbulo superior derecho, asociado a leve derrame pleural loculado.